Tomografía computada de tórax
Hallazgos: Vía aérea principal permeable. Atelectasia parcial de lóbulos inferiores y atelectasias subsegmentaria en língula y lóbulo medio. Moderado derrame pleural bilateral. No se observa neumotórax. Dilatación y defecto de llene hipodenso que compromete la porción distal de la vena yugular interna izquierda, vena braquicefálica izquierda, vena cava superior, cayado de la vena ácigos y vena ácigos hasta aproximadamente el nivel de la vena pulmonar superior, con extensión a la aurícula y orejuela derechas compatible con trombos. Tronco de la arteria pulmonar de calibre normal. Imágenes sugerentes de trombos en ramas subsegmentarias pulmonares bilaterales. Aorta torácica de calibre conservado. Corazón de tamaño normal. Moderado derrame pericárdico. Linfonodos supraclaviculares bilaterales, prevasculares, paratraqueales superiores e inferiores bilaterales, subcarinales y axilares bilaterales aumentados de tamaño hasta aproximadamente 17 mm. Aumento de densidad del tejido adiposo subcutáneo de la pared torácica y del mediastino, compatibles con edema. Desarrollo de circulación colateral venosa en mediastino y pared torácica especialmente a izquierda, con extravasacion de medio de contraste en la esponjosa de algunos cuerpos vertebrales dorsales
Impresión: Extensa trombosis venosa de aspecto agudo de vena cava superior, venas ácigos, braquiocefálico y yugular interna izquierda, con extensión a la aurícula derecha. Moderado derrame pleural bilateral y moderado derrame pericárdico. Atelectasia parcial de los lóbulos inferiores. Posible tromboembolismo pulmonar subsegmentario bilateral. Adenopatías axilares, supraclaviculares y mediastínicas bilaterales.